Tomografía computada de tórax
Hallazgos: Árbol tráqueo-bronquial principal permeable. Grandes vasos mediastínicos de trayecto y calibre normal. Pulmones poco insuflados Foco de condensación de lata densidad, con broncograma aereo en ambos lóbulos inferiores asociado con disminución de volumen pulmonar. No se observa derrame pleural. No se observa linfonodos mediastínicos aumentados de tamaño. Corazón de tamaño normal. Sonda esofago gastrica sin alteraciones en su trayecto visible.
Impresión diagnóstica: Atelectasias bibasales.